HALLAZGOS: Se logra adecuado contraste a nivel de arteria pulmonar y ramas segmentarias. No se observan defectos de llene sugerentes de émbolos. Arteria pulmonar a nivel de la bifurcación de calibre normal. Cámaras cardiacas de tamaño normal, sin desviación de septo y con relación VD/VI menor a 1. Árbol tráqueo-bronquial principal permeable. Grandes vasos mediastínicos de trayecto y calibre normal. Patron en mosaico de perfusion en ambos campos pulmonares, con discreto aumento de grosor de paredes bronquioales e impactación mucosa de bronquios subsegmentarios. No se observa derrame pleural. No se observa linfonodos mediastínicos aumentados de tamaño.
IMPRESIÓN: Examen negativo para tromboembolismo pulmonar. Patron en mosaico en ambos pulmonares sugerente de enfermedad de la vía aérea pequeña